HALLAZGOS: Tráquea y bronquios principales permeables. Engrosamiento difuso de paredes bronquiales, principalmente en lóbulos inferiores. Tenue opacidad en vidrio esmerilado en el lóbulo superior derecho, de aspecto residual. Opacidad de morfología triangular en el lóbulo superior izquierdo, de 1 cm aproximadamente, de aspecto cicatricial. Finas bandas lineales atelectásicas basales derechas. Superficies pleurales normales. Grandes vasos de configuración y calibre conservado. Corazón de tamaño normal. No se observan linfonodos hiliares o mediastínicos aumentados de tamaño.
IMPRESIÓN DIAGNÓSTICA: Engrosamiento de paredes bronquiales, de aspecto inflamatorio. No se observan otros hallazgos que destacar.